TC DE TÓRAX

DESCRIPCIÓN DE HALLAZGOS:
Se ha hecho evidente un nódulo pulmonar en el segmento ápico posterior del lóbulo superior izquierdo que mide 6 mm. de diámetro y en examen previo medía 3 mm. El nódulo de 3 mm. del segmento anterior no presenta cambios. No se observan focos de condensación ni signos de enfermedad intersticial. Enfisema centrolobulillar más destacado en las regiones superiores de ambos pulmones. Grandes vasos de configuración y calibre conservado. Ateromatosis aórtica y de arterias coronarias. Corazón de tamaño normal. No se observan linfonodos hiliares o mediastínicos aumentados de tamaño. Pequeño traqueocele derecho sin significado patológico. Glándulas suprarrenales normales. No se identifican lesiones óseas.

IMPRESIÓN:
Aumento de tamaño de un nódulo pulmonar en el lóbulo superior izquierdo.